TC de tórax
Descripción de hallazgos: Examen técnicamente adecuado, con una buena opacificación de entre pulmonar y de sus ramas. No se observa defectos de llene en el árbol arterial pulmonar sugerente de trombos. Tronco de la arteria pulmonar de 21 mm de diámetro. Cámaras cardíaca de tamaño conservado, con relación VD/VI. No se observa linfonodos mediastínicos aumentados de tamaño. No se observa derrame pleural ni pericárdico. Árbol traqueo-bronquial principal permeable. No se observa focos de condensación ni nódulos sospechosos. Esqueleto torácico sin lesiones traumáticas ni destructivas. Hallazgos: Examen sin evidencia de TEP.